Hallazgos:
Tráquea y bronquios centrales permeables. No observo áreas de condensación del parénquima pulmonar. Tampoco se observa nódulos sospechosos ni signos de compromiso intersticial. No hay derrame pleural ni pericárdico. Aorta y arteria pulmonar de calibre normal. Corazón de tamaño normal. No hay adenopatías mediastínicas. Leve engrosamiento difuso parietal del esófago torácico, de aspecto más probablemente inflamatorio. No hay adenopatías axilares ni supraclaviculares. Ateromatosis cálcica de la aorta y troncos supraaórticos. No se demostró derrame pleural ni pericárdico.

Impresión:
Sin evidencias de neumonía, engrosamiento del esófago torácico que puede corresponder a un cuadro de esofagitis. Ateromatosis aorto-coronaria.